Descripción de hallazgos: Tráquea y bronquios permeables. En el lóbulo medio se observan dos focos de condensación adyacentes de morfología nodular, que miden 2,4 y 2,5 cm de diámetro. Se asocian a leve dilatación bronquial a este nivel. Banda lineal de aspecto cicatricial en el segmento lingular inferior asociado a dilatación bronquial. Pequeños nódulos con morfología de árbol en brote y engrosamiento bronquial en el segmento posterior del lóbulo superior derecho. Grandes vasos de configuración y calibre conservado. Placas de calcio en la pared de la aorta. Corazón de tamaño normal. Pericardio sin alteración. Linfonodos mediastínicos normales.
Impresión: Focos de condensación en el lóbulo medio. Dado su morfología nodular se sugiere controlar hasta resolución. Banda cicatricial con dilatación bronquial en la língula. Ateroesclerosis aórtica.